Antecedentes: Metástasis cerebral. Obs primario pulmonar.
Descripción de hallazgos: Tráquea y bronquios permeables. Dilatación y engrosamiento bronquial en el segmento anterior del lóbulo superior derecho. Escasas imágenes de enfisema pulmonar. Nódulo espiculado rodeado de una halo de vidrio esmerilado en el lóbulo superior izquierdo de 33 mm, de aspecto neoplásico. Nódulo polilobulado, de 25 mm con algunas espículas en el segmento posterior del lóbulo inferior izquierdo. Algunos focos de vidrio esmerilado parcheado bilaterales. Superficies pleurales sin engrosamientos o derrame. Aorta torácica y arteria pulmonar de calibre conservado. Placas de ateroma en la pared aórtica. Corazón de tamaño normal. Adenopatías mediastínicas parcialmente delimitadas y heterogéneas, la mayor de ellas subcarinal de 30 mm. Adenopatías hiliares bilaterales, de mayor tamaño en el lado izquierdo de hasta 17 mm. Adenopatías periesofágicas y retrocrurales de menor tamaño. Adenopatías cervicales inferiores izquierdas de hasta 24 mm. No se observan lesiones óseas destructivas o infiltrativas.
Impresión: Nódulos pulmonares izquierdos de aspecto neoplásico, posiblemente lesiones sincrónicas. Sus características son sospechosas de adenocarcinoma. Adenopatías hiliares y mediastínicas. Adenopatías retrocrurales. Adenopatías cervicales inferiores izquierdas. Enfisema pulmonar. Bronquiectasias en el lóbulo superior derecho.